Descripción de hallazgos:
Árbol traqueo-bronquial principal permeable. Persisten las numerosas opacidades nodulares centrolobulillares en vidrio esmerilado con morfología de árbol en brote y asociados a engrosamiento de las paredes bronquiales, con algunas imágenes de impactación mucosa, que predominan en los segmentos basales de ambos lóbulos inferiores y lóbulo medio. Comparativamente con examen previo se han agregado pequeños focos de relleno alveolar en ambas regiones basales, algo mayores a izquierda y han aumentado las opacidades nodulares centrolobulillares del segmento anterior del lóbulo superior derecho y lóbulo medio. Corazón de tamaño normal. No se observa derrame pleural ni pericárdico. Grandes vasos mediastínicos de calibre y trayecto conservados. Catéter venoso central yugular derecho, con extremo distal en vena cava superior. Adenopatía paratraqueal inferior derecha de 12 mm, sin cambios. Esqueleto torácico sin lesiones agresivas ni infiltrativas evidentes. Pequeña hernia hiatal.

Impresión:
Hallazgos compatibles con bronquiolitis infecciosa, con mayor compromiso respecto a estudio previo, agregándose algunos pequeños focos de relleno alveolar en ambas bases pulmonares. Resto sin cambios significativos.